TC de tórax

Descripción de hallazgos:
Arbol traqueal permeable. Áreas de enfisema centrolobulillar en lóbulo superior derecho. Masa endobronquial de contorno lobulado de 32 mm en bronquio del lóbulo inferior izquierdo de difícil evaluación de extensión distal, con fenómenos de neumonitis post obstructiva y dilatación de estructuras bronquiales con lumen ocupado. No se observa derrame pleural, ni neumotórax. Grandes vasos mediastínicos de calibre y trayecto normal. Linfonodos mediastínicos de tamaño normal. Corazón de tamaño normal. No se observa derrame pericárdico. Reservorio y catéter de quimioterapia subclavio izquierdo con extremo distal en vena cava superior.

Impresión:
Masa endobronquial de aspecto neoplásico en bronquio del lóbulo inferior izquierdo asociado a fenómenos obstructivos a distal. Enfisema pulmonar.